Tomografía computada de tórax

Hallazgos:
Árbol traqueo-bronquial principal permeable. Pulmones adecuadamente insuflados, sin imágenes de condensación. Nódulo sólido de 3 mm en el segmento apical del lóbulo superior derecho, otro de 4 mm en el segmento lateral del lóbulo medio y otro también de 4 mm en la cisura mayor a izquierda. Superficies pleurales y pericardio sin alteraciones. Corazón de tamaño normal. Grandes vasos mediastínicos de trayecto y calibre normales. No se observan linfonodos mediastínicos aumentados de tamaño. Esqueleto torácico sin lesiones traumáticas ni infiltrativas evidentes.

Impresión:
Pequeños nódulos pulmonares de naturaleza indeterminada.